TOMOGRAFÍA COMPUTADA DE TÓRAX

DESCRIPCIÓN DE HALLAZGOS:
Tráquea y bronquios principales derecho e izquierdo permeables. Secreciones en tráquea y ocupación del bronquio para el lóbulo inferior derecho con atelectasia parcial lobar. Ha aparecido un foco de opacidad en vidrio esmerilado en el lóbulo superior derecho. Disminución de las opacidades en vidrio esmerilado peribronquiales y del engrosamiento septal del lóbulo superior derecho. Disminución del derrame pleural derecho, actualmente de leve cuantía, con un tubo de drenaje en espacio pleural en región basal posterior, bien posicionado. Persiste similar engrosamiento pleural asociado. Ha aparecido leve derrame pleural izquierdo con algunas bandas atelectásicas pulmonares izquierdas. Placas de ateroma hipodensas, algunas parcialmente calcificadas. En particular las placas de morfología irregular en aorta descendente no muestran cambios significativos. Tronco de la arteria pulmonar aumentada de calibre, mide 32 mm. No se observan defectos de llene en ramas principales evaluables. Corazón de tamaño normal. Adenopatías mediastínicas, periesofágicas, axilares bilaterales y cervicales inferiores, sin cambios significativos. Hernia hiatal por deslizamiento, con persistencia de líquido en el saco herniario, sin variación. En control actual se observa un hematoma en la región pectoral izquierda que mide aproximadamente 80 x 63 mm en sus diámetros axiales principales, ya visible al menos parcialmente en estudio tomográfico del 22/11/2017. Cambios edematosos de las partes blandas de la pared torácica derecha y adenopatías ipsilaterales de aspecto reactivo, sin cambios significativos. Resto del estudio no muestra nuevos hallazgos que consignar.

IMPRESIÓN:
Leve derrame pleural bilateral, a derecha de aspecto exudativo y con tubo bien posicionado. Persisten las atelectasias de ambos lóbulos inferiores. Aparece foco de opacidad en vidrio esmerilado en lóbulo superior derecho de aspecto inflamatorio infeccioso. Se ha hecho evidente un hematoma en la región pectoral izquierda.